TC de tórax

Hallazgos:
Vía aérea tráqueo-bronquial principal permeable. No se observan condensaciones. Área de vidrio esmerilado asociado a retículo segmento medial en relación a osteofito dorsal. No se observan nódulos. No se observa derrame pleural. Corazón de tamaño normal. Extensa ateromatosis de arterias coronarias derecha, válvula aórtica, arco aórtico y aorta descendente. Dilatación de aorta ascendente a 42 mm. Cambios degenerativos de la columna dorsal y de las articulaciones esterno-claviculares, con grandes osteofitos en la columna dorsal.

Impresión:
Extensa ateromatosis aórtica y coronaria. Cambios degenerativos de la columna dorsal.